TC de tórax
Hallazgos: Árbol traqueo-bronquial principal permeable. Pulmones adecuadamente insuflados, sin nódulos. Pequeña imagen de condensación en el segmento anterior del LSD adyacente a la cual se identifica un mínimo neumotórax laminar Asocia además enfisema de partes blandas de la región torácica y pectoral suprayacentes y axilar ipsilateral. Pericardio sin alteraciones. No se observa neumomediastino. Corazón de tamaño normal. Grandes vasos mediastínicos de trayecto y calibre normales. No se observan linfonodos mediastínicos aumentados de tamaño. Esqueleto torácico sin lesiones.
Impresión: Pequeña laceración periférica del LSD asociada a neumotórax laminar de escasa cuantía y enfisema de las partes blandas de la pared torácica y axilar ipsilaterales.